TC de tórax
Descripción de hallazgos: Árbol tráqueo-bronquial principal permeable. Grandes vasos mediastínicos de trayecto y calibre normal. Pulmones bien insuflados, con áreas de opacidad en vidrio esmerilado bilaterales y retículo intralobulillar, en algunas zonas asociadas a bronquiolectasias por tracción, lo que sugiere desarrollo de fibrosis. Nódulo de 4 mm de bordes poligonales en el segmento lateral del LII. Nódulo de 2,4 mm periférico en el segmento apicoposterior del lobulo superior. Dos nódulos subpleurales uno de 5 mm ubicado en el segmento medial del lóbulo medio, y otro de 6 mm ubicado en el segmento lateral del LII. Nódulo calcificado de 2 mm de diámetro en el segmento posterior del LSD. No se observa derrame pleural. No se observa linfonodos mediastínicos aumentados de tamaño. Corazón de tamaño normal.
Impresión: Las imágenes descritas son compatibles con residuos de su neumonia por Pneumocystis jiroveci o un SDRA en resolución, con zonas de fibrosis. Nódulos pulmonares de carácter indeterminado.